Informe de TC de tórax
Hallazgos: Árbol traqueo-bronquial principal permeable. No se observan imágenes de condensación ni nódulos sospechosos. Atelectasias subsegmentarias bibasales y en la língula. Leve neumotórax izquierdo. Extenso neumomediastino, que se extiende hacia craneal disecando los planos musculares cervicales y axial caudal al retroperitoneo, asociado a engrosamiento parietal circunferencial estenosante de los tercios medio y distal del esófago (extensión cráneo caudal aproximada de 10 cm), donde se identifica un defecto parietal con extravasación del medio de contraste a través de la pared anterior del esófago, a la altura del cuerpo vertebral T9, a aproximadamente 5,5 cm del cardias. No se observa derrame pleural. Corazón de tamaño normal. No se identifica derrame pericárdico. Calcificación del plano valvular aórtico. Grandes vasos mediastínicos de trayecto y calibre normales. Ateromatosis aórtica y de vasos supraaórticos. No se observan linfonodos mediastínicos ni hiliares aumentados de tamaño. Esqueleto torácico sin lesiones de aspecto agresivo. Nódulo hipodenso tiroideo derecho.
Impresión: Engrosamiento parietal de aspecto neoplásico del esófago medio - distal, con signos de perforación, neumomediastino, neumoretroperitoneo y leve neumotórax izquierdo secundarios. Ateromatosis aórtica y de vasos supraaórticos. Nódulo tiroideo derecho.